Tomografía computada de tórax

Descripción de hallazgos:
1.1 Grado de calcificación (0-3)* Aorta ascendente 1 Arco aórtico 2 Score de Agatston valvular aórtico 4330 UA 1.2 Mediciones raíz y aorta ascendente 1.2.1 Anillo valvular aórtico Calcificación grado 3 Medidas: Diámetro máximo 28,8 mm Diámetro mínimo 21,6mm Perímetro 8.43 cm Área de anillo 5,02 cm² Válvula aortica tricúspide, con velos engrosados y calcificados, con fusión parcial de sus velos que limita su apertura. Gruesa calcificación subvalvular de 9 mm. 1.2.2 Raíz aortica y aorta ascendente Calcificación grado 1. Medidas: Senos de Valsalva: 30,7mmx 29,9mm x31,6 mm. Unión sino-tubular 28 mm. Diámetro máximo aorta ascendente 32 mm. Altura CI - anillo: 14,2 mm Altura CD-anillo 14,6 mm 1.3 Arco aórtico Grado enfermedad 2 (0-3) Placas móviles: no 1.4 ANGULO MEJOR PROYECCION DE TRABAJO LAO 7° CRAN 12° 1. AORTA ABDOMINAL Aorta y sus ramas viscerales permeables, con marcada ateromatosis mixta predominantente calcificada. Diam min 11,4 mm. AAA: no Grado de calcio 3. Importante calcificación de arterias esplácnicas. Estenosis renal >50%: Bilateral, mayor a derecha. Menor impregnación cortical renal y signos de atrofia. Quiste renales bilaterales. 2. EJES ILIOFEMORALES DERECHO IZQUIERDO Diam min Calcio Tortuosidad Diam min Calcio Tortuosidad Iliaca común 8,6mm 3 1 9,6mm 2 1 Iliaca externa 8,4mm 1 No significativo 7,4mm 1 No Femoral común 7,5mm 1 No significativo 4,7mm 1 No DEFINICIONES Grado calcificación: 0=ausente, 1=leve, 2=moderado, 3=severo (anillo concéntrico). Troncos supraaórticos: Origen habitual de los vasos supraaórticos, los cuales se observan permeables. Presentan moderada cantidad de placas ateromatosas parcialmente calcificadas, las más significativa en arteria subclavia izquierda, donde existe una estenosis de al menos un 50% del lumen vascular. OTROS HALLAZGOS: Corazón aumentado de tamaño, con signos de hipertrofia ventricular izquierda. Calcificaciones extensas en vasos coronarios. Dependiente de la arteria femoral superficial derecha en su segmento proximal de identifica una formación pseudoaneurismática de 37 x 28 mm aproximadamente, con un cuello permeable de 5 mm. Hígado, vesícula, páncreas y suprarrenales, de forma y tamaño normales. Lesión focal hepática izquierda con características de un hemangioma. Bazo aumentado de tamaño, mide 13,5 cm. Riñones disminuidos de tamaño y grosor cortical, con múltiples pequeños quistes bilaterales. Divertículos de colon sin signos de complicaciones. Cambios aspecto edematosos del tejido adiposo del mesenterio y perirrenal. En el nivel T10-T11 se identifica destrucción e irregularidad de ambas plataformas vertebrales, con mayor compromiso del cuerpo de T11 y pérdida de la definición del disco intervertebral. Se asocia aumento de densidad y de volumen de las partes blandas adyacentes. Engrosamiento septal liso difuso de aspecto congestivo y leve derrame pleural bilateral. Imagen hipodensa parcialmente definida, con aparente realce en sus márgenes, en el aspecto anterior del músculo subescapular derecho, que mide 41 x 18 mm.

Impresión:
Acceso iliofemoral derecho permeable y de amplitud suficiente, con imagen de pseudoaneurisma arteria femoral superficial derecha. Acceso iliofemoral izquierdo, de amplitud insuficiente en origen de la arteria femoral común. Extensa enfermedad ateromatosa mixta de aorta y sus ramas principales según lo descrito, con estenosis de mayor a un 50% en arterias renales y arteria subclavia izquierda. Cardiomegalia, con hipertrofia ventricular izquierda. Ateromatosis de vasos coronarios Signos de nefropatía crónica. Hallazgos descritos en cuerpos vertebrales T10-T11 sugerentes de proceso inflamatorio infeccioso (espondilodiscitis). Se avisan estos hallazgos a médico en sala. Imagen hipodensa en relación al músculo subescapular derecho, que puede estar en el contexto de una colección ¿Inflamatorio - Infeccioso? Se estudio dirigido. Signos de congestión pulmonar y leve derrame pleural bilateral. Leve derrame pleural bilateral.